Informe de TC de tórax
Descripción de hallazgos: Árbol tráqueo-bronquial principal permeables. Engrosamiento bronquial bilateral. Pulmones adecuadamente insuflados. Tenues imágenes de enfisema. Quiste enfisematoso en el LSD de 11 mm. Tenues imágenes nodulares en vidrio esmerilado en las regiones superiores. No se observa imágenes de condensación ni nódulos pulmonares mayores a 6 mm. Superficies pleurales sin alteraciones. No se observa derrame pleural. Corazón de tamaño normal. Pericardio fino. Grandes vasos mediastínicos de trayecto y calibre conservados. Placas de ateroma en la aorta, una de ellas gruesa y de superficie levemente irregular en el cayado y otra en la aorta descendente. Calcificaciones en arteria descendente anterior. No se observa linfonodos mediastínicos aumentados de tamaño. No se observa lesiones óseas traumáticas ni infiltrativas.
Impresión: Enfisema pulmonar leve. Signos de bronquiolitis respiratoria. Ateromatosis aorto-coronaria.